Informe de TC de tórax

Descripción de hallazgos:
Se obtiene contraste adecuado de arteria pulmonar hasta ramas segmentarias. No se identifica defecto de llene sugerente de trombo. Tronco de la arteria pulmonar de calibre normal. Cámaras cardíacas de tamaño normal. Derrame pericárdico laminar (no visible en examen previo). Derrame pleural laminar en el seno costofrénico posterior izquierdo. Bandas atelectásicas subsegmentarias en ambos lóbulos inferiores y segmento lingular inferior. Los linfonodos mediastínicos y el nódulo prevascular adyacente a la aorta ascendente no presentan cambios significativos.

Impresión:
Sin evidencia de tromboembolia pulmonar